Tomografía computada de tórax
Hallazgos: Árbol tráqueo-bronquial principal permeable. Extenso foco de condensación con broncograma aéreo y vidrio esmerilado en el lóbulo superior izquierdo de leve mayor extensión que en estudio previo, asociado a múltiples nódulos algunos con areas lucentes centrales de predominio peribroncovascular en los lóbulos superior e inferior a izquierdo. Nódulos sólidos menores a 4 mm en pulmón derecho, sin cambios respecto a estudio previo. Superficies pleurales y pericárdicas sin alteraciones. Corazón de tamaño normal. Grandes vasos de calibre y trayecto conservados. Adenopatía paratraqueal inferior derecha que mide 14 mm (previamente 10 mm). No se observa otros linfonodos mayores a 10 mm hiliares ni mediastínicos. Esqueleto torácico sin lesiones destructivas. Tiroides heterogénea, con áreas hipodensas de hasta 6 mm, bilaterales. Incidentalmente se observa esteatosis hepatica y nefrolitiasis izquierda no obstructiva.
Impresión: El compromiso pulmonar izquierdo presenta leve progresión al comparar con estudio previo. Sus características son sospechosas de una enfermedad neoplásica. Indispensable estudio histológico. Adenopatía paratraqueal inferior derecha de leve mayor tamaño.